Antecedentes clínicos:
Dolor torácico.

Descripción de hallazgos:
Adecuada opacificación de la arteria pulmonar y sus ramas principales, no identificando defectos de llene en el árbol arterial sugerentes de tromboembolismo pulmonar. Corazón de tamaño normal, con adecuada relación de las cámaras ventriculares. No identifico trombos intracavitarios. Aorta torácica elongada y de calibre normal en todos sus segmentos. Arteria bronquial derecha de 3mm que nace de la aorta descendente, levemente dilatada. Vía aérea central principal permeable. No identifico focos de condensación ni nódulos pulmonares sospechosos. Discretos engrosamientos pleuro apicales bilaterales, inespecíficos. Leve enfisema centroacinar de predominio en lóbulos superiores. Marcado ascenso del hemidiafragma derecho, con mediastino algo desplazado a izquierda. Atelectasia de gran parte del lóbulo medio y del lóbulo inferior derecho de aspecto crónico, con menor calibre de la vena pulmonar inferior ipsilateral. Otras finas bandas atelectásicas también se observan en base pulmonar izquierda. Pericardio fino, sin derrame. No se observa derrame pleural. Linfonodos mediastínicos de tamaño normal Esqueleto torácico sin lesiones agresivas evidentes. Cambios degenerativos de la columna dorsolumbar Tiroides levemente aumentada de tamaño, con nódulos hipodensos de hasta 12 mm. En abdomen se identifican cambios postquirúrgicos de nefrectomía izquierda.

Impresión:
Examen negativo para tromboembolismo pulmonar. Leve enfisema pulmonar. Ascenso del hemidiafragma derecho, con atelectasia parcial de lóbulos medio e inferior derecho. Bocio nodular.